Descripción de hallazgos: Árbol traqueo-bronquial principal permeable. Pulmones sin imágenes de condensación. Opacidad alargada de 5 mm en el segmento lateral del LII con características de un broncocele (imagen 192) sin cambios. Nódulos calcificados sin cambios. No se observan nódulos sospechosos. Enfisema centrolobulillar leve de predominio en los lóbulos superiores. Superficies pleurales y pericardio sin alteraciones. Corazón de tamaño normal. Grandes vasos mediastínicos de calibre y trayecto normales. Linfonodo paratraqueal izquierdo de 9 mm, sin cambios. Espondilosis dorsal leve. Esqueleto torácico sin lesiones traumáticas ni infiltrativas. Reservorio de quimioterapia en región pectoral izquierda, con extremo distal en vena cava superior.
Impresión: Sin evidencia de diseminación torácica. Enfisema pulmonar leve.